TC DE TÓRAX

ANTECEDENTES:
Dolor torácico.

HALLAZGOS:
Tráquea y bronquios permeables, de calibre normal. No se observan focos de condensación o nódulos mayores de 3 mm. No se observa derrame pleural. Aorta torácica y arteria pulmonar de calibre conservado. Corazón de tamaño normal. No se observan adenopatías hiliares o mediastínicas. Linfonodos cervicales inferiores y axilares normales. Estructura ósea sin lesiones destructivas o infiltrativas.

IMPRESIÓN DIAGNÓSTICA:
Examen sin hallazgos patológicos.